INFORME DE TC DE TÓRAX
HALLAZGOS: Vía aérea principal tráqueo-bronquial permeable. No se observan imágenes sugerentes de condensación. Dos nódulos en vidrio esmerilado de 5mm, uno en el segmento anterior del lóbulo superior derecho (imagen 80), y otro en el segmento basal lateral del lóbulo inferior derecho (imagen 99). Nódulos sólidos, en el segmento apical del lóbulo superior derecho de 4mm (imagen 51), en el segmento lateral del lóbulo medio de 3mm (imagen 95) y en el segmento ápicoposterior del lóbulo superior izquierdo de 3mm (imagen 49). Pequeños nódulos subpleurales bilaterales. No se observa derrame pleural ni neumotórax. Grandes vasos de calibre y trayecto conservados. Corazón de tamaño normal. Adenopatía de 23 mm en su eje menor de ubicación retroesofágica inferior. Pericardio sin alteraciones. Sin lesiones óseas destructivas.
IMPRESIÓN DIAGNÓSTICA: Pequeños nódulos pulmonares bilaterales de naturaleza indeterminada. Adenopatía mediastínica inferior.